TC de tórax
Descripción de hallazgos: Árbol tráqueo-bronquial principal permeable. No se observa dilatación bronquial ni engrosamientos parietales bronquiales. Grandes vasos mediastínicos de trayecto y calibre normales. Pulmones sin imágenes de condensación ni nódulos sospechosos. No se observa derrame pleural. No se observa linfonodos mediastínicos aumentados de tamaño. Corazón de tamaño normal. Esqueleto torácico sin lesiones infiltrativas
Impresión diagnóstica: Examen sin hallazgos patológicos.